TOMOGRAFÍA COMPUTADA DE TÓRAX

HALLAZGOS:
Árbol traqueo-bronquial principal permeable. Leve enfisema paraseptal apical bilateral, similar a estudio previo. No se observa imágenes de condensación. Cambios post-quirúrgicos en relación a metastasectomías previas, con suturas metálicas en relación al nódulo en superficie mediastínica del LSD, el que no se visualiza actualmente, en relación al nódulo en segmento posterior del lóbulo superior derecho, que medía 7 mm, actualmente no se identifica y en relación al nódulo de 5 mm en el LM y el nódulo en el segmento basal lateral del LID, los que no se identifican. En relación a la cicatriz quirúrgica en el lóbulo inferior derecho se observa una imagen nodular de 10 mm de diámetro (imagen 233). Un nódulo del lóbulo superior izquierdo ha aumentado de tamaño, medía 3 mm y actualmente mide 5 mm. (Imagen 107) Derrame pleural marginal derecho. Corazón de tamaño levemente aumentado, con un área de adelgazamiento focal del septo interventricular, con leve abombamiento hacia el VD, similar al estudio previo. Grandes vasos mediastínicos de trayecto y calibre normales. Placas ateromatosas calcificadas aórticas y en arterias coronarias, con un stent en la coronaria descendente anterior. No se observa linfonodos mediastínicos aumentados de tamaño. Reservorio de quimioterapia pectoral anterior derecho, con extremo de catéter en vena cava superior, sin cambios. Electrodos epipericárdicos abandonamos Fractura de la quinta costilla derecha con signos de consolidación en evolución. Suturas metálicas esternales.

IMPRESIÓN:
Cambios quirúrgicos pulmonares derechos. Opacidad nodular en relación a cicatriz quirúrgica en el lóbulo inferior derecho. Aumento de tamaño un nódulo pulmonar izquierdo. Leve enfisema pulmonar.